Tomografía computada de tórax

Hallazgos:
Vía aérea principal permeable. Tubo traqueal con extremo a 30 mm de la carina. Escasas secreciones en el lumen traqueal. Foco de condensación en segmentos basales del lóbulo inferior derecho. Atelectasia pasiva del lóbulo inferior izquierdo. Engrosamiento septal interlobulillar y de insterticio axial más evidente en los lóbulos superiores. Opacidades en vidrio esmerilado centro -lobulillares más evidentes en lóbulos superiores. Derrame pleural de moderada cuantía mayor a izquierda. Tronco de la arteria pulmonar aumentado de calibre, con un diámetro de 33 mm. Resto de grandes vasos mediastínicos de trayecto y calibre conservados. Calcificaciones parietales aórticas y coronarias. Vía venosa central subclavia derecha con extremo a nivel de la vena cava superior. Corazón aumentado de tamaño. Linfonodo subcarinal aumentado de tamaño, mide 12 mm en su eje menor. Linfonodo paratraqueal superior derecho y subcarinal calcificados. Sonda esofágica avanzada al menos hasta el antro. Ascitis. Edema del plano celular subcutáneo.

Impresión diagnóstica:
Condensación en el lóbulo inferior derecho y opacidades en vidrio esmerilado, probablemente de naturaleza inflamatoria-infecciosa. Atelectasia en el lóbulo inferior izquierdo. Cardiomegalia. Signos de edema intersticial pulmonar. Adenopatía subcarinal. Derrame pleural bilateral de moderada cuantía, mayor a izquierda. Ascitis.